TOMOGRAFÍA COMPUTADA DE TÓRAX

HALLAZGOS:
Tráquea y bronquios principales permeables. Divertículo traqueal posterolateral derecho de 12 mm, no complicado. No se observa imágenes de condensación. Ha aparecido un pequeño nódulo sólido de 2 mm en el segmento superior del lóbulo inferior derecho (imagen 101). Superficies pleurales sin alteraciones. Corazón de tamaño normal, sin derrame pericárdico. Calcificaciones del plano valvular aórtico. Grandes vasos mediastínicos de trayecto y calibre normales. Ateromatosis aórtica y de vasos supraaórticos. No se observan linfonodos mediastínicos, hiliares ni axilares aumentados de tamaño. Reservorio de quimioterapia en región pectoral derecha parcialmente visualizado, con extremo del catéter en unión cavo atrial. Dos nódulos mamarios con calcificación periférica del cuadrante superointerno derecho, sin cambios. Pequeña hernia hiatal por deslizamiento. Esqueleto torácico sin lesiones de aspecto agresivo.

IMPRESIÓN DIAGNÓSTICA:
Pequeño nódulo pulmonar en el lóbulo inferior derecho de reciente aparición. Resto del estudio sin variaciones significativas.